Descripción de hallazgos:
Examen técnicamente adecuado, con buena opacificación de la arteria pulmonar y sus ramas. No se observan defectos de llene en el árbol arterial pulmonar compatibles con trombos. Tronco de la arteria pulmonar de 31 mm de diámetro. Cardiomegalia, de predominio bi auricular y de cavidades derechas. Calcificaciones coronarias. No se observa derrame pericárdico. Grandes vasos mediastínicos de trayecto habitual. Ateromatosis calcificada de vasos supraaórticos y aorta. No se observan linfonodos mediastínicos aumentados de tamaño. Derrame pleural bilateral moderado, de leve menor cuantía en estudio previo, sin signos de loculación. Árbol traqueo-bronquial principal permeable. Opacidades en vidrio esmerilado difusas bilaterales, de similar densidad, extensión y distribución que en el estudio previo. Se asocian a leve engrosamiento septal liso. Atelectasia - condensación de los segmentos superiores y basales posteriores de ambos lóbulos inferiores, de mayor extensión que en estudio previo. Esqueleto torácico sin lesiones de aspecto agresivo. Fracturas recientes de los arcos costales de la 5ª, 6ª, 7ª y 8ª costillas derechas. En las porciones visibles del abdomen se identifica cirrosis hepática asociado a esplenomegalia y colecistolitiasis. Cuerpo extraño metálico pectoral derecho, sin cambios.

Impresión:
Examen sin evidencias de tromboembolismo pulmonar. Signos de edema pulmonar, de similar cuantía. Atelectasia - condensación en los aspectos posteriores de ambos lóbulos inferiores, de mayor extensión. Derrame pleural bilateral moderado, algo menor. Cardiomegalia. Dilatación del tronco arteria pulmonar. Fracturas costales recientes derechas. Resto del estudio sin variaciones significativas.